TC de tórax
Hallazgos: Árbol traqueo bronquial principal permeable. No se observan linfonodos mediastínicos aumentados de tamaño. Las estructuras vasculares mediastínicas no presentan alteraciones. Pulmones bien insuflados, sin sombras de condensación . Pequeño nodulo calcificado paracisural en el segmento superior del lobulo inferior derecho. No se observa derrame pleural. Cámaras cardíacas de tamñao normal.
Impresión: Examen sin hallazgos patológicos significativos.